Hallazgos: Árbol traqueo-bronquial principal permeable. Pulmones adecuadamente insuflados, no se observa imágenes de condensación. Opacidades en vidrio esmerilado bilateral con patrón en mosaico sin evidencias de panalización, de predominio en los lóbulos inferiores. Nódulo de 6 mm en segmento apical del LSD (imagen 69). Nódulo de 3 mm en segmento superior del LSD (imagen 160). Nódulo de 6 mm en vidrio esmerilado en LII (imagen 175). Superficies pleurales y pericardio sin alteraciones. Corazón de tamaño normal. Grandes vasos mediastínicos de trayecto y calibre normales. No se observan linfonodos mediastínicos aumentados de tamaño. Esqueleto torácico sin lesiones. Espondilosis dorsal.
Impresión: Nódulos pulmonares inespecíficos. Se sugiere controlar. Vidrio esmerilado con patrón en mosaico que puede corresponder a cambios inflamatorios.